Informe de TC de tórax

Descripción de hallazgos:
Árbol traqueo-bronquial principal permeable. Bronquiectasias cilíndricas en el lóbulo medio, en relación a una cicatriz lineal parcialmente calcificada del parénquima adyacente.. Engrosamientos pleurales apicales, con calcificaciones a izquierda, de aspecto cicatricial. Pulmones sin imágenes de condensación ni nódulos sospechosos. Superficies pleurales y pericardio sin alteraciones. Corazón de tamaño normal. Grandes vasos mediastínicos de trayecto y calibre normales. Placas ateromatosas calcificadas aórticas y vasos supraórticos. No se observa linfonodos mediastínicos aumentados de tamaño. Esqueleto torácico sin lesiones traumáticas ni infiltrativas evidentes. La región sub escapular bilateral se observan imágenes plana con densidad partes blandas de aproximadamente 7 mm a izquierda y 8 mm derecha, consistentes con elastofibroma dorsal.

Impresión:
Pequeñas bronquiectasias cilíndricas de lóbulo medio, paracicatriciales. Ateromatosis aórtica. Elastofibroma dorsal.